Informe de TC de tórax

Antecedentes clínicos:
Neumomediastino.

Hallazgos:
Tráquea y bronquios permeables. Persiste el derrame pleural bilateral, leve derecha y al menos moderado en el lado izquierdo. Atelectasia pasiva en los lóbulos inferiores, mayor a izquierda. No han aparecido focos de condensación o nódulos. Banda atelectásica basal derecha. Corazón y grandes vasos sin cambios. Leve derrame pericárdico, sin cambios Neumomediastino leve, que se distribuye principalmente en la región paratraqueal, que ha disminuido al correlacionar con radiografías previas. No se observan colecciones ni signos inflamatorios del mediastino. Enfisema de las partes blandas del cuello y supraclavicular derecho. Edema de pared torácica.

Impresión diagnóstica:
Neumomediastino leve, menor que en exámenes anteriores. Sin hallazgos sugerentes de mediastinitis. Moderado derrame pleural izquierdo y leve a derecha, similar a estudio previo. Atelectasia en los lóbulos inferiores, mayor a izquierda. Leve derrame pericárdico.